Hallazgos:
Examen técnicamente adecuado, con buena opacificación de la arteria pulmonar y sus ramas. No se observan defectos de llene en el árbol arterial pulmonar compatibles con trombos. Tronco de la arteria pulmonar de 30 mm de diámetro. Corazón levemente aumentado de tamaño, con relación VD/VI < 1. Destaca extensa enfermedad ateromatosa aortica con múltiples placas heterogéneas y de contornos irregulares. Se identifican cuatro aneurismas saculares en aorta torácica, uno en aorta ascendente de 18 x 10 mm, otro adyacente al origen de la arteria subclavia izquierda que mide 32 x 23 mm , otro en relación al ligamento aortopulmonar que mide 19 x 23 mm y en aorta descendente de 41 x 31 mm. No se identifican evidentes flap de disección ni áreas hiperdensas en fase sin contraste. Algunos linfonodos mediastínicos aumentados de tamaño de hasta 10 mm. Moderado derrame pleural bilateral mayor a izquierda, con componente intracisural a derecha. Pulmones poco insuflados. Engrosamiento del intersticio peribroncovascular de predominio central, con engrosamiento septal y algunas tenues opacidades en vidrio esmerilado sugerente de edema intersticial pulmonar. No se observan focos de condensación. Enfisema centrolobulillar leve.

Impresión diagnóstica:
Examen sin evidencias de tromboembolismo pulmonar. Signos de edema intersticial pulmonar asociado a derrame pleural bilateral. Extensa enfermedad ateromatosa aórtica con 4 imágenes compatibles con aneurismas saculares sin evidencias de complicación actual. Se sugiere controlar. Cardiomegalia. Leve dilatación de arteria pulmonar. Enfisema leve.